TC DE TÓRAX

DESCRIPCIÓN DE HALLAZGOS:
Examen limitado por artefacto de movimiento. Árbol traqueo-bronquial principal permeable. Bronquiectasias cilíndricas en el segmento apicoposterior de lóbulo superior izquierdo asociado a bandas parenquimatosas, de aspecto cicatricial. Otras bronquiectasias cilíndricas aisladas en segmento lingular. Nódulo sólido de 5 mm ubicado en el segmento basal lateral del lóbulo inferior derecho (imagen 149, serie 1). Otro nódulo sólido subpleural de 6 mm ubicado en el mismo segmento (imagen 173, serie 1). Se reconoce una área parcheada de pequeños nódulos centrolobulillares en el segmento lateral del lóbulo medio, algunos con disposición en "árbol en brote". No se identifica imágenes de condensación. Superficies pleurales y pericardio sin alteraciones. Corazón aumentado de tamaño, predominantemente en ambas aurículas. Grandes vasos mediastínicos de trayecto y calibre normales. Ateromatosis calcificada aórtica y de vasos coronarios. No se observa linfonodos mediastínicos aumentados de tamaño. Esqueleto torácico sin lesiones

IMPRESIÓN:
Foco de bronquiolitis en el lóbulo medio, de aspecto inflamatorio - Infeccioso. Nódulos pulmonares derechos, de carácter indeterminado. Bronquiectasias lobares izquierdas, de aspecto cicatricial. Cardiomegalia. Ateromatosis calcificada aórtica y de vasos coronarios.